Informe de TC de tórax
Hallazgos: Vía aérea principal permeable. Parénquima pulmonar sin cambios. No ha aparecido neumotórax ni derrame pleural. Tiroides levemente aumentada de tamaño, con pequeño nódulo hipodenso. Grandes vasos mediastínicos permeables. Leve dilatación de arterias bronquiales desde el arco aórtico y aorta descendente proximal. Corazón de tamaño normal. Extenso derrame pericárdico con densidad de agua, sin nódulos ni engrosamiento del pericardio, sin cambios. Linfonodos mediastínicos paratraqueal superior derecho, retrotraqueal y paraaórticos de hasta 8 mm. Hernia hiatal con fondo gástrico ascendido al tórax. Secuela de fractura del tercio medio de la clavícula derecha. Resto del examen sin cambios significativos.